INFORME DE TC DE TÓRAX

DESCRIPCIÓN DE HALLAZGOS:
Árbol traqueo - bronquial principal permeable. No se observa focos de condensación. Bandas atelectásicas basales bilaterales. Atelectasia parcial del segmento lingular inferior izquierdo. En la de una. Nódulo sólido de 7 mm (imagen 244) de bordes lisos y definidos, en segmento basal posterior de LII, sin variaciones respecto a examen previo. No se observan otros nódulos mayores a 4 mm. No se observa derrame pleural ni pericárdico. Corazón de tamaño normal. Grandes vasos mediastínicos de calibre y trayecto normales. Placas calcificadas en aorta y coronarias. Ganglios mediastínicos e hiliares aumentados de tamaño y densidad, de hasta 13 mm, sin cambios al comparar con estudio anterior. Espondilosis dorsal multisegmentaria. Lesión lítica de bordes escleróticos y parcialmente definidos, no expansiva, que respeta cortical, en arco costal posterior de 4a costilla izquierda, sin cambios, y que puede corresponder a un pequeño foco de displasia fibrosa. Lesión hiperdensa en arco costal anterior de 6ta costilla compatible con foco de enostosis. No se observan otras lesiones óseas traumáticas ni infiltrativas. Dos lesiones hepáticas hipodensas de aspecto quístico en segmentos VII y VI.

IMPRESIÓN:
Nódulo pulmonar sólido izquierdo sin variación respecto a examen previo. Ganglios mediastínicos aumentados de tamaño, sin cambios, que posiblemente están en el contexto del antecedente de trabajo en minería. Ateromatosis aorto-coronaria. Quistes hepáticos simples.